Informe de TC de tórax
Descripción de hallazgos: Examen técnicamente adecuado, con buena opacificación de la arteria pulmonar y sus ramas principales. No se observan defectos de llene categóricos en el árbol arterial pulmonar compatibles con trombos. Tronco de la arteria pulmonar de 24 mm de diámetro. Cámaras cardiacas de tamaño conservado, con relación VD/VI < 1. Grandes vasos mediastínicos de trayecto y calibre normales. Como variante la arteria vertebral izquierda se origina en el arco aórtico. Adenopatías subcarinales e hiliares bilaterales de hasta 14 mm. Superficies pleurales y pericardio sin alteraciones. Árbol traqueo-bronquial principal permeable. Aumento de la extensión y densidad de las opacidades parenquimatosas, apareciendo nuevos focos de vidrio esmerilado y aumentando las condensaciones de predominio periférico y en regiones posteriores de ambos campos pulmonares. Esqueleto torácico sin lesiones agresivas evidentes. Disminución difusa de la densidad hepática, compatible con esteatosis.
Impresión: Examen sin evidencias de tromboembolismo pulmonar. Aumento del compromiso pulmonar multifocal. Adenopatías mediastínicas e hiliares bilaterales. Esteatosis hepática.